TC DE TÓRAX

DESCRIPCIÓN DE HALLAZGOS:
Artefactos de movimiento que limitan parcialmente la evaluación. Árbol traqueo-bronquial principal permeable, con algunas secreciones traqueales. Tubo endotraqueal a 49 mm de la carina. Leve engrosamiento de las paredes bronquiales. Ascenso moderado del aspecto posterior del hemidiafragma derecho, sin cambios. Atelectasias de ambos lóbulos inferiores. Moderado derrame pleural derecho, sin signos de tabicación. Ha aparecido leve derrame pleural izquierdo. Ya no se observa las opacidades focales con atenuación en vidrio esmerilado en el lóbulo superior izquierdo, sin embargo, se ha hecho evidente un pequeño foco en vidrio esmerilado en el segmento apical ipsilateral. (Imagen 76) Leve enfisema pulmonar de predominio paraseptal. Catéter venoso yugular derecho con extremo distal en vena cava superior. El tronco de la arteria pulmonar se encuentra aumentado de calibre, mide 37 mm de diámetro. El resto de los vasos mediastínicos de calibre y trayecto conservados. Corazón de tamaño normal. No se observa derrame pericárdico. Adenopatía cervical inferior izquierda hasta 12 mm. No se observa linfonodos mediastínicos aumentados de tamaño. Cuerpo extraño en la base pulmonar derecha (proyectil), sin cambios. Esqueleto torácico sin lesiones traumáticas ni infiltrativas evidentes. Sonda enteral con extremo distal en cuerpo gástrico.

IMPRESIÓN:
Ascenso del hemidiafragma derecho. Moderado derrame pleural derecho y leve izquierdo. Atelectasias de ambos lóbulos inferiores. Foco de aumento atenuación en vidrio esmerilado superior izquierda que puede ser de origen inflamatorio. Leve enfisema pulmonar.